INFORME DE TC DE TÓRAX

DESCRIPCIÓN DE HALLAZGOS:
Examen técnicamente adecuado, con buena opacificación de la arteria pulmonar y sus ramas. No se observan defectos de llene en el árbol arterial pulmonar compatibles con trombos. Tronco de la arteria pulmonar de 24 mm de diámetro. Cámaras cardiacas de tamaño conservado, con relación VD/VI < 1. Restantes grandes vasos mediastínicos sin alteraciones. No se observan linfonodos mediastínicos aumentados de tamaño. Superficies pleurales y pericardio sin alteraciones. No se observa derrame pleural. Árbol traqueo-bronquial principal permeable. Cambios de aspecto cicatricial en el ápice izquierdo y segmento superior del LII. Opacidades de relleno alveolar en la base derecha, asociado a nódulos centrolobulillares en ambos campos pulmonares, algunos con patrón en árbol en brote especialmente a derecha. Nódulos sólidos de 6 mm en segmento basal anterior y de 5 mm en segmento superior del LID. Quistes pulmonares aislados. Esqueleto torácico sin lesiones traumáticas ni infiltrativas evidentes.

IMPRESIÓN DIAGNÓSTICA:
Examen sin evidencias de tromboembolismo pulmonar. Opacidades de relleno alveolar y nódulos centrolobulillares con patrón en árbol en brote, de aspecto inflamatorio-infeccioso. Nódulos sólidos basales derechos, de naturaleza indeterminada. Quistes pulmonares aislados. Cambios de aspecto cicatricial a izquierda.